TC de tórax

Hallazgos:
Árbol traqueobronquial principal permeable. No se observan imágenes de condensación. Ha aparecido un nódulo en vidrio esmerilado de 9 mm en el segmento posterior del lóbulo superior derecho (imagen 147). El compromiso pulmonar con retículo periférico bilateral de predominio basal y posterior con bronquiolectasias por tracción no presenta cambios significativos. Superficies pleurales y pericardio sin alteraciones. No se observa derrame pleural. Suturas metálicas en la región subpleural posterior del lóbulo superior derecho. Grandes vasos mediastínicos de calibre y trayecto normales. Corazón de tamaño normal. No se observan linfonodos mediastínicos ni hiliares aumentadas tamaño. No se observan lesiones traumáticas ni destructivas del esqueleto torácico.

Impresión:
Enfermedad intersticial difusa con escasos elementos de fibrosis, estable Nódulo pulmonar derecho, de naturaleza indeterminada. Se sugiere control.